INFORME DE TC DE TÓRAX
HALLAZGOS: Árbol traqueobronquial principal permeable, de calibre normal. Pulmones adecuadamente insuflados. Extensas opacidades en vidrio esmerilado parcheadas bilaterales, de distribución periférica y peribroncovascular, con compromiso de todos los lóbulos pulmonares y en mayor cuantía de las regiones medias y superiores. En algunas áreas se asocia discreto engrosamiento liso de los septos, así como algunas bandas parenquimatosas paralelas a la superficie pleural también son visibles. No se aprecian focos de condensación ni nódulos pulmonares sospechosos. Quiste pulmonar de 9 mm de pared fina en segmento posterior del lóbulo superior derecho. No se observa derrame pleural. Corazón de tamaño normal. Pericardio fino, sin derrame Grandes vasos mediastínicos de calibre conservado. Linfonodos mediastínicos de tamaño normal. Esqueleto torácico sin lesiones de aspecto agresivo. Cambios degenerativos de columna dorsal.
IMPRESIÓN: Extensas opacidades en vidrio esmerilado multifocales de aspecto inflamatorio infeccioso y que pueden estar en contexto de la evolución de infección por Sars Cov 2. Se sugiere correlacionar con estudios previos si se encuentran disponibles.